Informe de TC de tórax

Hallazgos:
Vía aérea principal permeable. No se observan imágenes de condensación. Fenómenos atelectásicos en língula y lóbulos inferiores. Enfisema pulmonar paraseptal y centrolobulillar, con dos focos de mayor tamaño en el segmento anterior del lóbulo superior izquierdo y en la región medial del lóbulo inferior derecho, ambos en relación a grandes osteofitos adyacentes. Opacidades reticulares en la periferia del lóbulo superior derecho, inespecíficas, posiblemente residuales. Nódulos de 7 mm subpleurales en relación a la cisura menor. Derrame pleural laminar izquierdo. Grandes vasos mediastínicos de calibre normal, con algunas placas de ateroma calcificadas en el arco aórtico. Corazón de tamaño normal. Linfonodos mediastínicos de tamaño normal.

Impresión:
Atelectasias subsegmentarias en língula y lóbulos inferiores. Enfisema pulmonar. Nódulos pulmonares subpleurales derecho de naturaleza indeterminada. Ateromatosis cálcica aórtica.